Tomografía computada de tórax
Hallazgos: Artefacto por movimiento respiratorio de predominio en las bases, o que degrada la calidad de la imagen. Árbol tráqueo bronquial principal permeable. Opacidades reticulares intralobulillares de predominiol periférico, asociado a bronquiectasias por tracción y algunos focos de panal en lóbulos superiores. Formación quística de 17 mm. en el segmento posterior del lóbulo superior derecho, inespecífico. Aéreas de vidrio esmerilado difuso y aparición de algunos focos de relleno alveolar de distribución en parche en el lóbulo superior derecho. Corazón aumentado de tamaño. Aumento de calibre del tronco de la arteria pulmonar hasta 32 mm. Aorta de calibre normal. Ateromatosis cálcica. Calcificaciones coronarias. Adenopatías paratraqueales superiores e inferiores bilaterales, subaórticas, prevasculares y subcarinales de hasta 15 mm. Esqueleto óseo sin lesiones traumáticas ni infiltrativas evidentes.
Impresión: Los hallazgos descritos en el parénquima pulmonar corresponden a enfermedad pulmonar difusa con fibrosis, posible patrón UIP, con aumento del compromiso con respecto a examen previo. Focos de relleno alveolar y vidrio esmerilado bilateral que pueden traducir cambios inflamatorios sobreagregados. Adenopatías mediastínicas. Aumento de calibre de la arteria pulmonar. Ateromatosis aorto-coronaria.